Tomografía computada de tórax
Descripción de hallazgos: Árbol tráqueo-bronquial principal permeable. Grandes vasos mediastínicos de trayecto y calibre normal. Pulmones bien insuflados, se observan múltiples nódulos en todos los segmentos pulmonares, en forma bilateral, el mayor de ellos mide 8 mm, ubicado en el segmento medial del lóbulo medio. No se observa derrame pleural. No se observa linfonodos mediastínicos aumentados de tamaño. Pequeño linfonodo de 4mm en la grasa epipericárdica paracardiaca. Corazón de tamaño normal.
Impresión: Múltiples nódulos pulmonares bilaterales. Dado su número y tamaño variable considerar implantes secundarios.